Tomografía computada de tórax

Hallazgos:
Vía aérea principal permeable. Tubo endotraqueal bien posicionado. Extenso neumotórax bilateral de al menos 50%. A derecha se identifica dos tubos pleurales, uno con extremo en el vértice del hemitórax y otro con extremo hacia posterior. A izquierda se observa un tubo pleural en situación posterior. Focos de condensación en segmentos posteriores de ambos pulmones. Numerosas imágenes quísticas alargadas pulmonares bilaterales de predominio en lóbulos superiores y hacia anterior. Grandes vasos mediastínicos de trayecto y calibre conservados. Catéter venoso yugular derecho con extremo en aurícula derecha. Corazón de tamaño conservado. Linfonodos mediastínicos e hiliares aumentados de tamaño. Sonda enteral con extremo infradiafragmático.

Impresión:
Extenso neumotórax bilateral en tratamiento. Focos de condensación pulmonares bilaterales. Numerosas imágenes aéreas quísticas bilaterales posiblemente en el contexto de barotrauma.